Informe de TC de tórax

Hallazgos:
Árbol traqueo-bronquial principal permeable. No se observa imágenes de condensación. Nódulo adosado a pleura de 5 mm en el segmento lateral del lóbulo medio (imagen 184) y de 5 mm en el segmento basal lateral del lóbulo inferior derecho (imagen 255). No se observa signos de enfermedad intersticial pulmonar. Superficies pleurales y pericardio sin alteraciones. Corazón de tamaño normal. Grandes vasos mediastínicos de trayecto y calibre normales. No se observa linfonodos mediastínicos aumentados de tamaño. Esqueleto torácico sin lesiones traumáticas ni infiltrativas evidentes. Pequeña hernia hiatal por deslizamiento.

Impresión:
Pequeños nódulos pulmonares derechos, de naturaleza indeterminada. Pequeña hernia hiatal.